Tomografía computada de tórax

Hallazgos:
Tráquea y bronquios de calibre normal, permeables. No se observa áreas de condensación. Leve enfisema centrolobulillar. Nódulo en vidrio esmerilado de 11 mm asociado a dilatación bronquiolar en el segmento apical del lóbulo superior derecho que no ha variado significativamente de tamaño. Opacidades en vidrio esmerilado bibasales que desaparecen en adquisición en prono. No hay evidencia de derrame pleural. Corazón de tamaño y configuración normal. Calcificación en el anillo mitral. Arteria pulmonar de calibre conservado. Aorta calibre y trayecto normales. No se han agregado adenopatías mediastínicas ni axilares. Pequeña hernia diafragmática posterior derecha, con contenido adiposo. No se observa lesiones óseas infiltrativas. Muy pequeños nódulos hipodensos tiroideos.

Impresión diagnóstica:
Nódulo en vidrio esmerilado persistente del lóbulo superior derecho, sin cambios significativos.